TC de tórax
Hallazgos: Árbol tráqueo-bronquial principal permeable. Grandes vasos mediastínicos de trayecto y calibre normal. Placas ateromatosas calcificadas. Se identifica varios nódulos pulmonares bilaterales. De los nódulos pre existentes, la mayoría permanecen estables en tamaño y los restantes han disminuido de tamaño. Sin embargo han aparecido al menos 6 nuevos nódulos pulmonares, el mayor de ellos de aproximadamente 4,5 mm. Enfisema pulmonar centrolobulillar. No se observa derrame pleural. No se observa linfonodos mediastínicos aumentados de tamaño. Corazón de tamaño normal. Calcificaciones en arterias coronarias
Impresión: Nódulos pulmonares de aparición reciente. Disminución de tamaño o estabilidad de los nódulos pulmonares preexistentes . Enfisema pulmonar. Ateromatosis calcica aortica y coronaria.